Informe de TC de tórax
Hallazgos: Árbol traqueo-bronquial principal permeable, con secreciones mucosas en su interior. Engrosamiento difuso de las paredes bronquiales. No se observa focos de condensación ni nódulos pulmonares sospechosos. Superficies pleurales y pericardio sin alteraciones. Corazón de tamaño conservado. Calcificaciones coronarias. Grandes vasos mediastínicos de calibre normal. Placas ateromatosas calcificadas aórticas y en troncos supraaórticos. No se identifica linfonodos mediastínicos aumentados de tamaño. Pequeña hernia hiatal por deslizamiento. Várices esofágicas. No se observa lesiones óseas traumáticas ni destructivas.
Impresión: Ateromatosis aortocoronaria. Pequeña hernia hiatal.